TC de tórax
Hallazgos: Árbol tráqueo-bronquial principal permeable. Grandes vasos mediastínicos de trayecto y calibre normal. Calcificaciones parietales en arco aórtico. Pulmones bien insuflados, sin imágenes de condensación. Los nódulos visibles previamente se presentan sin cambios. Hay un nódulo de 3 mm en el segmento superior del LII que no estaba presente en estudio anterior. No se observa derrame pleural ni neumotórax. Banda atelectásica basal derecha. No se observa linfonodos mediastínicos aumentados de tamaño. Corazón de tamaño normal. Cambios degenerativos de la columna dorsal.
Impresión: Nódulos pulmonares sin cambios. Nódulo en el segmento superior del LII no visible en estudio previo. Ateromatosis cálcica de la aorta abdominal.